Informe de TC de tórax

Descripción de hallazgos:
Vía aérea principal permeable. No se observan focos de condensación. Bandas atelectásica basales derechas. Han aparecido algunas opacidades centrolobulillares en vidrio esmerilado en el segmento lateral del lóbulo medio. Nódulo adosado a la pleural de 4 mm, en el segmento lateral del LM compatible con linfonodo, sin cambios. No se observa derrame pleural. Grandes vasos mediastínicos de trayecto y calibre normal. Placas de ateroma calcificadas aórticas y en arterias coronarias. No se observa linfonodos mediastínicos aumentados de tamaño. Corazón de tamaño normal. Cateter subclavio izquierdo con extremo distal en vena cava superior. Cambios degenerativos de columna dorsal. No se observan lesiones óseas de aspecto agresivo.

Impresión:
Opacidades en vidrio esmerilado en el lóbulo medio, posiblemente de naturaleza inflamatoria/infecciosa Nódulo adosado a la pleura compatible con linfonodo. Ateromatosis aórtica y coronaria.